Tomografía computada de tórax

Hallazgos:
Árbol traqueo-bronquial principal permeable. Campo pulmonar izquierdo adecuadamente insuflado. Ascenso del hemidiafragma derecho. No se observan imágenes de condensación ni nódulos sospechosos. Bandas atelectásicas subsegmentarias basales derechas, con mayor compromiso del segmento basal anterior. Pericardio sin alteraciones. Corazón de tamaño normal. Grandes vasos mediastínicos de trayecto y calibre normales. Arco y porción descendente de la aorta y tronco braquiocefálico derecho con placas parietales calcificadas. No se observan linfonodos mediastínicos aumentados de tamaño. Esqueleto torácico sin lesiones traumáticas ni infiltrativas evidentes. Espondilosis dorsal. Incidentalmente se aprecian al menos 3 lesiones hipodensas hepáticas de hasta 50 mm.

Impresión diagnóstica:
Bandas atelectásicas basales derechas Ateromatosis aórtica y del tronco braquiocefálico derecho.. Lesiones hipodensas hepáticas de naturaleza indeterminada.